Informe de TC de tórax

Descripción de hallazgos:
No se observan defectos de llene endovasculares en el árbol arterial pulmonar compatibles con trombos. Grandes vasos mediastínicos sin alteraciones. Corazón de tamaño normal. Linfonodos mediastínicos de tamaño normal. Pericardio sin alteraciones. Árbol traqueo-bronquial principal permeable. Pulmones adecuadamente insuflados, con foco de condensación y atelectasia parcial de ambos lóbulos inferiores. Opacidad en vidrio esmerilado mal delimitada de 7 mm en la língula. Derrame pleural leve bilateral Esqueleto torácico sin lesiones.

Impresión diagnóstica:
Condensación y atelectasia parcial en los ambos lóbulos inferiores. Derrame pleural leve bilateral.